Tomografía computada de tórax

Hallazgos:
Tráquea y bronquios principales permeables. Opacidades nodulares centrolobulillares en vidrio esmerilado de los lóbulos superiores, sin cambios. También se observa algunos nodulos de mayor densidad, no mayores de 5 mm de diámetro, también sin cambios significativos. Material de sutura en el lóbulo superior izquierdo. No se observan focos de condensación ni nódulos pulmonares sospechosos. Superficies pleurales sin alteraciones. Corazón de tamaño normal. Pericardio fino. Grandes vasos mediastínicos de trayecto y calibre normal. Leve ateromatosis aórtica y de vasos supraaórticos, con estenosis de aproximadamente el 50% del origen de la arteria subclavia izquierda. No se observan linfonodos mayores de 10 mm. Acuñamiento anterior de los cuerpos vertebrales de T9 y T12. Fracturas consolidadas costales bilaterales.

Impresión diagnóstica:
Pequeños nódulos pulmonares solidos estables en tamaño. Opacidades centrolobulillares en lobulos superiores, posiblemente bronquiolitis respiratoria asociada a hábito tabáquico. Ateromatosis aórtica y de vasos supraaórticos. Acuñamiento de cuerpos vertebrales y secuelas de fracturas costales.